Tomografía computada de tórax
Descripción de hallazgos: Árbol traqueo-bronquial principal permeable. Atelectasias subsegmentarias conocidas de la língula y del LSD. Pequeño nódulo pulmonar sólido de 3 mm en el segmento lateral del LM (imagen 165), sin cambios. Parénquima pulmonar sin imágenes de condensación. Superficie pleural y pericardio sin alteraciones. Hernia hiatal con ascenso del fondo gástrico. Pequeña hernia de Bochdalek derecha. Corazón de tamaño conservado. Grandes vasos mediastínicos de trayecto y calibre normales. No se observan adenopatías mediastínicas según criterio de tamaño. No se identifican lesiones óseas traumáticas. Lesiones líticas de T11 y T12, impresionan de aspecto no agresivo.
Impresión: Pequeño nódulo pulmonar derecho sin cambios.